Antecedentes clínicos de estenosis aórtica severa. Estudio prequirúrgico. Hallazgos. Tráquea y bronquios permeables. Engrosamiento difuso de las paredes bronquiales. No se identifica áreas de condensación. Leve enfisema pulmonar paraseptal en lóbulos superiores. No se observa nódulos pulmonares de carácter sospechoso. Líneas parenquimatosas arciformes periféricas en el lóbulo inferior izquierdo. No hay evidencia derrame pleural. Placas pleurales calcificadas en superficies mediastínica y diafragmática del lóbulo inferior izquierdo. Corazón de tamaño conservado. Múltiples calcificaciones en arterias coronarias y stent en arteria circunfleja. No se observa derrame pericárdico. Moderada esclerosis válvular aórtica. Arteria pulmonar de calibre normal. Ateromatosis aórtica hipodensa concéntrica difusa. Placas de ateroma cálcicas en aorta ascendente tubular proximal. No se observan placas de ateroma calcificadas en segmento distal próximo al cayado aórtico. Leve ateromatosis cálcica en el cayado aórtico, aorta torácica descendente y en troncos vasculares supraaórticos. Reservorio de quimioterapia, con extremo distal de catéter en vena cava superior. Linfonodos calcificados en mediastino. No se observa adenopatías. No se identifica lesiones óseas. Cambios degenerativos de la columna dorsal. La distancia mínima del esternón al pericardio es de aproximadamente 8 mm, medido en el cuerpo distal. Aaerobilia.

Impresión:
Signos de valvulopatía aórtica. Ateromatosis aortocoronaria. Leve enfisema pulmonar. Signos de enfermedad pleuropulmonar relacionada a asbesto a izquierda.